Descripción de hallazgos:
Se obtiene adecuada opacificación de la arteria pulmonar y sus ramas. Tronco de la arteria pulmonar de calibre normal (2,4 cm). No hay imágenes endoluminales sugerentes de trombos. Aorta de calibre y trayecto normal.. Traquea y bronquios principales permeables. Campos pulmonares bien expandidos. Se observa atelectasia pulmonar bibasal pasiva, secundaria a derrame pleural bilateral leve a derecha y moderado a izquierda. Corazón de tamaño normal. Derrame pericárdico moderada cuantía.

Impresión:
Examen negativo para TEP. Derrame pleural bilateral, leve a derecha y de moderada cuantía a izquierda, asociado a atelectasia pulmonar pasiva bibasal. Derrame pericárdico moderado.